TC DE TÓRAX
HALLAZGOS: Árbol traqueo-bronquial principal permeable. Condensación y atelectasia en el segmento basal posterior del lóbulo inferior izquierdo. Fenómenos atelectásicos en lóbulos superiores, lóbulo medio y lóbulo inferior derecho. Mínimo derrame pleural basal izquierdo. Pericardio sin alteraciones. Corazón aumentado de tamaño, con mayor volumen de la aurícula izquierda. Calcificación en velo valvular mitral. Grandes vasos mediastínicos de trayecto y calibre normales. Algunos linfonodos mediastínicos menores de 10 mm. Hemangioma óseo en el cuerpo vertebral T10. El resto del esqueleto torácico no presenta lesiones destructivas. Nódulos tiroideos bilaterales, el mayor hipodenso a izquierda de 13 mm. Lesión focal renal izquierda, redondeada, de 21 mm, hipodensa, posiblemente quística.
IMPRESIÓN: Condensación y atelectasia en el segmento basal posterior del lóbulo inferior izquierdo, asociada a derrame pleural laminar. Cardiomegalia.